Hallazgos:
No se observa defectos de llene en el árbol arterial pulmonar compatibles con trombos. Tronco de la arteria pulmonar de 22 mm de diámetro. Aorta torácica de calibre y trayecto conservados en todos sus segmentos. Arterias bronquiales de calibre menor a 2 mm. Corazón de tamaño normal. No se observan adenopatías mediastínicas ni hiliares. No se observa derrame pleural ni pericárdico. Árbol traqueo-bronquial principal permeable. No se observa engrosamiento bronquial. Pulmones adecuadamente insuflados, con focos de condensación con broncograma aéreo, en los segmentos apical del LSD y anterior y ápico-posterior del LSI, asociados a imágenes de árbol en brote y densidad en vidrio esmerilado. Otras áreas de árbol en brote se identifican en los segmentos basal anterior y lateral del LID y en el segmento superior del LII. Se observan dos nódulos pulmonares sólidos de 5 y 16 mm en la región central del LII, en la bifurcación en bronquios basales anteromedial y lateral y otros ovalados de hasta 9 mm ipsilaterales

Impresión:
Focos de condensaciones multifocales, asociados a imágenes en árbol en brote. Considerar etiología infecciosa como primera posibilidad. Nódulos pulmonares sólidos de naturaleza indeterminada.